Informe de TC de tórax

Hallazgos:
Se obtiene contraste adecuado de la arteria pulmonar y sus ramas. El tronco de la arteria pulmonar se observa de calibre normal. No se observa defecto de llene sugerente de trombo. Cámaras cardíacas discretamente aumentadas de tamaño, particularmente cámaras izquierdas. Derrame pleural bilateral de moderada cuantía. Enfisema centro-lobulillar. Cirugía de re-vascularización miocárdica. No se observa signos de edema pulmonar.